TC de tórax
Hallazgos: Árbol traqueo-bronquial principal permeable. No se observa focos de condensación. Las opacidades nodulares en vidrio esmerilado del lóbulo superior derecho y del lóbulo superior izquierdo no son evidentes en este estudio. Estabilidad en el tamaño de los nódulos sólidos derechos, uno en el segmento anterior del lóbulo superior (imagen 86) y otro en el segmento basal lateral del lóbulo inferior (imagen 204). Atelectasia del segmento superior del lóbulo inferior derecho con bronquiectasias y pequeños nódulos calcificados, sin cambios. Fino retículo subpleural bibasal asociado a algunos septos engrosados, sin bronquiolectasias por tracción ni panal, que persiste en adquisición en prono y que no era tan evidente en examen previo. Pleura y pericardio sin alteraciones. Corazón de tamaño normal. Grandes vasos mediastínicos de trayecto calibre normales. Ateromatosis aórtica, coronaria y de vasos supraaórticos. Linfonodos paratraqueal inferior derecho e hiliares derechos calcificados. No se observa linfonodos mediastínicos o hiliares mayores de 10 mm. Esqueleto torácico sin lesiones óseas traumáticas ni de aspecto agresivo. Espondilosis y osteocondrosis dorsal. Pequeña hernia hiatal por deslizamiento. Dilatación de la vía biliar intrahepática izquierda y extrahepática, de hasta 16 mm en el colédoco.
Impresión: Resolución de las opacidades en vidrio esmerilado. Estabilidad de los pequeños nódulos pulmonares derechos. Leve retículo subpleural bilateral, que puede corresponder a enfermedad pulmonar intersticial inicial. Atelectasia crónica del segmento superior del lóbulo inferior derecho. Ateromatosis aortocoronaria y de vasos supraórticos. Resto del estudio sin cambios.